TOMOGRAFÍA COMPUTADA DE TÓRAX
HALLAZGOS: Tráquea y bronquios principales permeables, de calibre conservado. Se observan bronquiectasias cilíndricas en lóbulo superior derecho y lóbulo medio asociado a leves cambios cicatriciales, focal en segmento anterior del LSD y basal en lóbulo medio. No observo imágenes de condensación ni nódulos pulmonares mayores a 3 mm. Escaso enfisema paraseptal en ambos ápices y, centrolobulillar bibasal. Superficies pleurales lisas, sin derrame. Grandes vasos mediastínicos de trayecto y calibre conservado. Corazón de tamaño conservado. Pericardio sin alteraciones. Linfonodos mediastínicos hiliares menores a 10 mm. Reservorio en el aspecto anterior del pectoral izquierdo con una línea venosa subclavia izquierda, con su extremo distal a nivel de la vena cava superior.
IMPRESIÓN: Sin hallazgos sugerentes de diseminación secundaria en el tórax. Leves cambios cicatriciales asociado a bronquiectasias cilíndricas en lóbulo superior derecho y lóbulo medio. Enfisema pulmonar.